INFORME DE TC DE TÓRAX
DESCRIPCIÓN DE HALLAZGOS: Árbol traqueo-bronquial principal permeable. Pulmones adecuadamente insuflados, presenta algunas opacidades nodulares mal definidas periféricas en ambos lóbulos superiores. Nódulo subsólido de 5 mm apical derecho (imagen 36). Superficies pleurales y pericardio sin alteraciones. Corazón de tamaño normal. Leve derrame pericárdico. Grandes vasos mediastínicos de trayecto y calibre normales. Ateromatosis del cayado aórtico y aorta descendente. No se observan linfonodos mediastínicos aumentados de tamaño. Esqueleto torácico sin lesiones destructivas. Lesiones degenerativas de la columna dorsal.
IMPRESIÓN: Pequeño nódulos subsólido superior derecho inespecífico. Leve derrame pericárdico.